Hallazgos:
Árbol traqueobronquial principal permeable. Atelectasias lineales organizadas en ambos lóbulos inferiores, mayor a izquierda. No se demostró nódulos o masas pulmonares. Pequeñas opacidades centrolobulillares en lóbulos superiores, compatible con bronquiolitis respiratoria. Corazón y vasos del mediastino de calibre y trayecto normal. No hay alteración de la pleura, ni el pericardio. No se demostró lesiones óseas traumáticas, ni destructivas.

Impresión:
Sin evidencia de diseminación torácica. Atelectasias organizadas basales. Leve bronquiolitis respiratoria.